Tomografía computada de tórax
Hallazgos: Los focos de condensación pulmonar bilateral permanece sin variaciones importantes. No se han agregado otros focos de condensación. Discreto derrame pleural bilateral. Aumento del derrame pericárdico al comparar con estudio anterior. Grandes vasos y corazón sin cambios. Vía venosa con extremo en vena cava superior.